TC de tórax
Hallazgos: Tubo endotraqueal bien situado. Catéter venoso central con extremo distal en aurícula derecha. Sonda enteral avanzada hasta antro gástrico. Se logra adecuado contraste a nivel de arteria pulmonar y ramas segmentarias. No se observan defectos de llene sugerentes de trombos. Arteria pulmonar a nivel de la bifurcación de calibre normal, mide 29 mm a nivel del tronco. Cámaras cardiacas de tamaño normal, sin desviación de septo y con relación VD/VI menor a 1. Árbol tráqueo-bronquial principal permeable. Grandes vasos mediastínicos de trayecto y calibre normal. Pulmones hipo insuflados, con focos de condensación y disminución de volumen en lóbulos inferiores y lóbulo medio. No se observa derrame pleural. No se observa linfonodos mediastínicos aumentados de tamaño.
Impresión: Examen negativo para tromboembolismo pulmonar. Focos de condensación y atelectasia en lóbulos inferiores y lóbulo medio